Tomografía computada de tórax

Descripción de hallazgos:
Árbol traqueo bronquial principal permeable. Un nódulo pulmonar, de 3 mm en segmento superior del lóbulo inferior izquierdo, que ha disminuido de tamaño respecto a estudio previo disponible, resto de nódulos descritos de aquel estudio no han variado significativamente. Significativa disminución de tamaño de linfonodos mediastínicos, persistiendo algunos linfonodos levemente aumentados de tamaño en ubicación para-traqueal inferior, que no superan los 7 mm de diámetro menor. Ha disminuido el derrame pericárdico, siendo actualmente laminar. El corazón se observa aumentado de tamaño, llama la atención el aumento de calibre de la aurícula izquierda. Aorta y arteria pulmonar permeables. Derrame pleural derecho de leve cuantía, sin variaciones al comparar con examen previo, no se observa realce de las hojas pleurales ni signos de loculación. Han disminuido de tamaño las adenopatias axilares bilaterales y ha disminuido también el edema de la pared torácica, persistiendo un edema localizado a nivel del pared torácica inferior derecha. Persisten lesiones nodulares tiroideas, sin variaciones.

Impresión:
Control de linfoma, significativa disminución de tamaño de adenopatias mediastínicas y de un nódulo del lóbulo inferior izquierdo. Persistencia de un derrame pleural derecho de carácter leve. Disminución de tamaño de adenopatias axilares y disminución del edema de la pared torácica inferior derecha. Cardiomegalia.